Hallazgos:
Aorta ascendente, arco aórtico y aorta descendente permeables, de trayecto y calibre conservados. Se identifican algunas placas ateromatosas marginales, algunas de ellas calcificadas en el arco aórtico y aorta descendente que no determinan estenosis significativas. No se identifican flaps de disección ni dilataciones aneurismáticas. Como variante anatómica se identifica origen de la arteria carótida común izquierda desde el tronco braquiocefálico. Tronco de la arteria pulmonar de 26 mm de diámetro. Venas yugulares y vena cava superior permeable, de calibre conservado. No se observan linfonodos mediastínicos aumentados de tamaño. Superficies pleurales y pericardio sin alteraciones. Árbol traqueo-bronquial principal permeable. No se observan imágenes de condensación ni nódulos sospechosos. Esqueleto torácico sin lesiones traumáticas ni infiltrativas evidentes. Hernia hiatal, con fondo gástrico a nivel intratorácico.

Impresión:
Examen negativo para síndrome aórtico agudo. Ateromatosis aórtica, sin estenosis significativas. Hernia hiatal,